Informe de TC de tórax

Hallazgos:
Examen técnicamente adecuado, con opacificación apropiada de la arteria pulmonar y sus ramas. No se observan defectos de llenado en la circulación arterial pulmonar compatibles con trombos. Tronco de la arteria pulmonar de 25 mm de diámetro. Cámaras cardiacas de tamaño conservado, con relación VD/VI < 1. Aorta y vena cava superior de calibre normal. Ateromatosis aórtica, coronaria y de troncos arteriales supraórticos. Árbol traqueo-bronquial principal permeable. Pulmones adecuadamente insuflados, sin focos de condensación ni nódulos de aspecto sospechoso. Superficies pleurales y pericardio sin alteraciones. No se observan linfonodos mediastínicos aumentados de tamaño. Esqueleto torácico sin lesiones de aspecto agresivo. Lesión quística renal izquierda de hasta 5 cm, parcialmente visible, sin cambios.

Impresión diagnóstica:
Examen sin evidencias de tromboembolismo pulmonar. Resto del estudio sin cambios.